Informe de TC de tórax

Hallazgos:
Masa de 10 cm de diámetro en el lobulo inferior izquierdo, comprometiendo fundamentalmente los segmentos basal anteromedial y basal lateral, protruyendo en el bronquio lobar. Contacta ampliamente con la superficie pleural periférica, diafragmática y mediastínica y probablemente con el pericardio. Nódulos pulmonares bilaterales (al menos 9), los más grandes ubicados en el lóbulo superior derecho que miden hasta 2 cm de diámetro mayor, con igual densidad a la masa pulmonar antes descrita. Se identifican además linfoadenopatías ubicadas en el hueco supraclavicular derecho de hasta 1.8 cm, en ambas cadenas subclavias de hasta 1.2 cm, en el espacio prevascular de hasta 1.2 cm, paratraqueales derechas, de hasta 12 mm, y algunas más pequeñas paraaorticas y subcarinal. Linfonodos hiliares izquierdos aumentados de tamaño, de 2,4 cm Arteria pulmonar, aorta torácica y origen de vasos supraaórticos, permeables, de calibre y configuración normales. Corazón de tamaño normal, no se identifica derrame pericárdico. No se identifica derrame pleural ni neumotórax. En el lóbulo tiroideo derecho se identifica una masa de centro hipodenso, de 4,5 cm de diámetro mayor que reemplaza casi la totalidad del lóbulo tiroideo a este nivel.

Impresión:
Masa pulmonar basal izquierda de características neoplásicas, asociado a nódulos pulmonares bilaterales y adenopatías en las cadenas linfáticas anteriormente descritas, compatibles con metástasis. Masa tiroidea derecha de naturaleza indeterminada.